Hallazgos:
Árbol tráqueo-bronquial principal permeable. Engrosamiento bronquial bilateral. Secreciones en la traquea. Aorta ascendente de 30 mm de diámetro, aorta descendente de 25 mm de diámetro, tronco de la arteria pulmonar de 24 mm de diámetro. Todos los valores antes mencionados en rango normal. Calcificaciones en arterias coronarias. Nódulo de 9 mm en el segmento apicoposterior del LSI que se relaciona íntimamente con una arteria y una vena pulmonar, sospechoso de una MAV. Engrosamiento de septos interlobulillares en la língula, en la base del pulmón derecho y en el lóbulo medio. Nódulos pulmonares en la língula de hasta 9 mm y uno en el LID en relación a las zonas de engrosamiento septal. Atelectasia subsegmentaria basal izquierda. Escaso derrame pleural bilateral, mayor a derecha. Linfonodos mediastínicos de tamaño normal. Corazón prominente en el ventrículo izquierdo. Pequeña hernia hiatal por deslizamiento. Espondilosis dorsal. Quiste de 20 mm de diámetro en el segmento VI del hígado.

Impresión diagnóstica:
Nódulo pulmonar izquierdo sospechoso de una MAV. Signos de edema pulmonar. Derrame pleural bilateral leve. Aterosclerosis aortica y coronaria